Tomografía computada de tórax
Antecedentes: Neoplasia de colon. Control. Se compara con tomografía de 18 marzo de 2019.
Hallazgos: Vía aérea permeable. Parénquima sin focos de condensación ni nódulos sospechosos. Superficies pleurales normales. Corazón y grandes vasos sin variaciones. No han aparecido adenopatías hiliares o mediastínicas. Estructura ósea sin lesiones destructivas o infiltrativas.
Impresión diagnóstica: Sin evidencia diseminación torácica.